Tomografía computada de tórax
Hallazgos: Examen limitado por artefacto de movimiento respiratorio, con buena opacificación de la arteria pulmonar y sus ramas. No se observan defectos de llenado en el árbol arterial pulmonar compatibles con trombos. Tronco de la arteria pulmonar de calibre normal, mide 27 mm de diámetro. Cámaras cardiacas de tamaño conservado, con relación VD/VI < 1. Posible hipertrofia miocárdica, en este estudio no gatillado. Resto de los grandes vasos mediastínicos de calibre normal, con ateromatosis aórtica calcificada. Adenopatía paratraqueal inferior izquierda de 11 mm, sin cambios de tamaño respecto a estudio previo. Superficies pleurales y pericardio sin alteraciones. No se identifica derrame ni neumotórax. Vía aérea principal permeable. El compromiso pulmonar multifocal persiste de similar extensión aunque las condensaciones de lóbulos superiores ahora corresponden principalmente a vidrio esmerilado, persistiendo focos de condensación de mayor tamaño en los lóbulos inferiores. Esqueleto torácico sin lesiones de aspecto agresivo. Artrosis glenohumeral derecha acentuada. Secuelas de fracturas costales anteriores derechas. Fractura del aspecto posterior del cuerpo vertebral de T12, con leve pérdida de alineamiento del muro posterior vertebral. Vía venosa central de inserción periférica con extremo distal en vena cava superior. Sonda de alimentación con extremo distal en cuerpo gástrico. Nódulos tiroideos izquierdos.
Impresión: Examen sin evidencias de tromboembolismo pulmonar. Neumonía multifocal de leve menor extensión que en estudio previo. Adenopatía paratraqueal inferior izquierda, sin cambios respecto a estudio previo. Nódulos tiroideos izquierdos.